Hallazgos:
Árbol traqueobronquial principal permeable. No se observan focos de condensación. Nódulo con calcificación central de 9 mm adyacente a cisura oblicua derecha (imagen 225), sin cambios respecto a estudio previo, benigno. Otros pequeñas imágenes poligonales menor a 3 mm pericisurales (imágenes 185 y 188), con aspecto de linfonodos, sin cambios. No han aparecido otros nódulos. Derrame pleural leve bilateral, mayor a izquierda. Corazón de tamaño normal, pericardio fino. Grandes vasos mediastínicos de calibre trayecto normal. No observo adenopatías. Linfonodos calcificados hiliares derechos. Reservorio pectoral derecho con catéter con extremo distal en auricula derecha. No identifico lesiones óseas de aspecto agresivo.

Impresión:
Leve derrame pleural bilateral.